TC de tórax
Hallazgos: Se obtiene adecuado contraste de la arteria pulmonar y sus ramas, presentando artefacto de movimiento, lo que disminuye la sensibilidad del examen. En estas condiciones, no se identifican defectos de llene en el tronco de la arteria pulmonar, sus ramas principales, segmentarias y subsegmentarias. El tronco pulmonar presenta un diámetro de 2.9 cm. La relación ventrículo derecho / ventrículo izquierdo es menor a 1, y el corazón presenta tamaño habitual. Aorta de trayecto y calibre habitual con múltiples placas de ateroma cálcico. No se observan linfonodos mediastínicos aumentados en tamaño. Areas de vidrio esmerilado en el aspecto posterior de ambas bases, hallazgo secundario a una falta de adecuada inspiración al momento de la adquisición. No se identifican masas pulmonares.
Impresión diagnóstica: Examen negativo para tromboembolismo pulmonar. Algunas placas de ateroma cálcico de la aorta torácica sin signos de complicación.